TC de tórax
Descripción de hallazgos: Vía aérea principal permeable. Algunas bronquiectasias cilíndricas en lóbulos inferiores, con secreciones en el lumen. Tenue atenuación en mosaico pulmonar bilateral, que se acentúa en la adquisición de espiración. No se observa focos de condensación ni nódulos sospechosos. No se observa derrame pleural. Corazón de tamaño normal. Calcificación del anillo mitral. No se observa derrame pericárdico. Grandes vasos mediastínicos de calibre normal. Calcificaciones parietales de la aorta. No se observaron adenopatías. Esqueleto torácico sin lesiones traumáticas ni destructivas. Pequeña hernia hiatal por deslizamiento. Calcificación hepática.
Impresión: Bronquiectasias en lóbulos inferiores y algunos signos sugerentes de bronquiolitis constrictiva. Ateromatosis aórtica. Pequeña hernia hiatal.